Hallazgos: Arbol tráqueo bronquial principal permeable, No se observa el nódulo del lóbulo inferior izquierdo descrito en examen previo, Superficies pleurales y pericardio sin alteraciones. Corazón de tamaño normal. Grandes vasos mediastínicos de trayecto y calibre normales. Escasas placas ateromatosas en arco aortico. No se observa linfonodos mediastínicos aumentados de tamaño.
Impresión: Ateromatosis aortica